TC de tórax

Hallazgos:
Tráquea y bronquios principales permeables. Pulmones bien insuflados, sin imágenes de condensación. Pequeño nódulo de 2 mm en segmento anterior basal izquierdo (imagen 236). No se observa nódulos pulmonares sospechosos. Superficies pleurales y pericardio sin alteraciones. Corazón de tamaño normal. Grandes vasos mediastínicos de trayecto y calibre normal. No se observa linfonodos mediastínicos mayores de 10 mm. No se identifica lesiones óseas traumáticas ni destructivas. Signos de discopatía dorsal multisegmentaria. Lesión focal hepática hipodensa de 28 mm en el segmento VIII, inespecífica. Ateromatosis calcificada de aorta abdominal y en origen de arteria mesentérica superior.